Tomografía computada de tórax
Hallazgos: Examen con artefacto por movimiento respiratorio, que degrada la calidad de la imagen, con buena opacificación de la arteria pulmonar y sus ramas. No se observan defectos de llene en el árbol arterial pulmonar compatibles con trombos. Tronco de la arteria pulmonar de 29 mm de diámetro. Cámaras cardiacas de tamaño conservado, con relación VD/VI < 1. Calcificaciones en arterias coronarias. Aorta de calibre normal, con placas calcificadas parietales. No se observan linfonodos mediastínicos aumentados de tamaño. Superficies pleurales y pericardio sin alteraciones. Árbol traqueo-bronquial principal permeable. Pulmones sin imágenes de condensación ni nódulos sospechosos, con fenómenos atelectásicos bibasales y en lóbulo medio. Esqueleto torácico sin lesiones destructivas. Calcificación esplénica de 7 mm, inespecífica.
Impresión: Examen sin evidencias de tromboembolismo pulmonar. Ateromatosis aortocoronaria.